Informe de TC de tórax

Hallazgos:
Árbol tráqueo-bronquial principal permeable. Aorta discretamente dilatada, mide 39 mm de diámetro en su porción ascendente y 30 mm en su porción descendente. Tronco de arteria pulmonar de calibre normal (30 mm). Aorta ascendente prominente, que sobresale en contorno mediastínico superior derecho. Calcificaciones parietales escasas del arco aórtico. Puente coronario de arteria mamaria interna izquierda a arteria descendente anterior y puente coronario de aorta a arteria circunfleja aparentemente. El puente de la mamaria interna izquierda provoca desplazamiento del contono mediastinico a nivel del arco aortico y ventana aortopulmonar. Pulmones bien insuflados, sin sombras de condensación ni nódulos. No se observa derrame pleural. No se observa linfonodos mediastínicos aumentados de tamaño. Corazón de tamaño normal. Suturas metálicas de esternotomía. Espondilosis dorsal.

Impresión:
Doble puente coronario. Aorta levemente dilatada. Tanto la aorta ascendente como el puente coronario de la mamaria interna izquierda podrían determinar imagen de ensanchamiento mediastínico en radiografía de torax. Espondilosis dorsal.